INFORME DE TC DE TÓRAX

HALLAZGOS:
Árbol traqueobronquial principal permeable. Elevación de hemidiafragma izquierdo. Grandes vasos mediastínicos de trayecto y calibre normales. No se observa focos de condensación. Nódulo en vidrio esmerilado de 7 mm en segmento apicoposterior del lóbulo superior izquierdo (imagen 103), de similares características. No han aparecido otros nódulos. Superficies pleurales sin alteraciones. Leve cantidad de líquido pericárdico, sin cambios. No se identifica adenopatías mediastínicas. Corazón de tamaño normal. No se observa lesiones óseas torácicas destructivas.

IMPRESIÓN DIAGNÓSTICA:
Nódulo subsólido pulmonar izquierdo, sin cambios.